TC DE TÓRAX
HALLAZGOS: Suturas metálicas de estereotomía contínuas. Árbol traqueo bronquial principal permeable, con leve engrosamiento de las paredes bronquiales y bronquiectasias cilíndricas en el segmento anterior del lóbulo superior derecho. Opacidades nodulares con morfología en árbol en brote de predominio en el lóbulo superior derecho. Opacidades reticulares con engrosamiento intersticial inter e intralobulillar, asociado a áreas de vidrio esmerilado, de distribución periférica y peribroncovascular en el segmento anterior del LSD y segmento basal posterior de ambos lóbulo inferiores. Foco de condensación en el segmento medial del lóbulo medio y segmento lingular inferior. Múltiples pequeños nódulos pulmonares, algunos sólidos y otros en vidrio esmerilado, en ambos campos pulmonares, el mayor de 8 mm, en vidrio esmerilado, en el lóbulo medio. No se observan signos de derrame pleural ni neumotórax. Grandes vasos mediastínicos de calibre y trayecto conservado. Se observan algunas calcificaciones a nivel de las arterias coronarias. Corazón de tamaño conservado. No se evidencian linfonodos aumentados de tamaño a nivel mediastínico ni hiliar.
IMPRESIÓN: Signos de enfermedad de la vía aérea pequeña, con características de bronquiolitis. Foco de condensación en el segmento medial del lóbulo medio y segmento lingular inferior. Signos de enfermedad intersticial difusa, posiblemente secundario a toxicidad a drogas, en el contexto clínico de la paciente. Nódulos pulmonares de naturaleza indeterminada. Ateromatosis cálcica coronaria.